DESCRIPCIÓN DE HALLAZGOS:
Árbol traqueo bronquial principal permeable. Tubo traqueal a 31 mm de la carina. Extenso compromiso alveolar bilateral, caracterizado por opacidades en vidrio esmerilado confluentes y engrosamiento septal, de predominio central y levemente mayor a derecha, con algunas áreas de condensación periféricas en lóbulos superiores y lóbulo medio. Atelectasia parcial de los lóbulos inferiores. Derrame pleural bilateral leve, mayor a izquierda. Leve a moderado derrame pericárdico. Corazón de tamaño normal. Grandes vasos mediastínicos de calibre y trayecto conservados. Linfonodos mediastínicos de tamaño normal. Esqueleto torácico sin evidencia de lesión traumática ni infiltrativa. Sonda enteral avanzada hacia el estómago. Catéteres yugulares bilaterales, el derecho con extremo en aurícula derecha y el izquierdo en vena cava superior. Bazo aumentado de tamaño, mide 14,6 mm de longitud. Líquido peritoneal laminar en la gotera parietocólica izquierda.

IMPRESIÓN:
Hallazgos compatibles con hemorragia alveolar difusa en evolución. Derrame pleural bilateral leve, mayor a izquierda. Leve a moderado derrame pericárdico. Esplenomegalia.